Informe de TC de tórax
Hallazgos: Corazón y vasos mediastínicos de calibre y trayecto normal, no observo adenopatías mediastínicas, hiliares, ni supraclaviculares. Incidentalmente se ve tiroides aumentada de tamaño y de aspecto multinodular. Traquea y los bronquios principales se ven permeables, pulmones insuflados, sin imágenes de consolidación, atelectasia ni masas, escasas bulas aisladas. No observo alteraciones significativas del esqueleto torácico.
Impresión diagnóstica: Estudio sin evidencia de lesión neoplásica intratorácica.